Informe de TC de tórax
Hallazgos: Árbol tráqueo-bronquial principal permeable. Grandes vasos mediastínicos de trayecto y calibre normal. No se observa dilatación de las arterias bronquiales. Pulmones bien insuflados, con múltiples focos parcheados de opacidades en vidrio esmerilado, de predominio periféricos, más acentuados en los lóbulos inferiores, língula y lóbulo medio. No se observa engrosamiento intersticial ni signos de fibrosis. Nódulo sólido de 4 mm en el segmento lateral del lóbulo inferior derecho. No se observa derrame pleural. No se observa linfonodos mediastínicos aumentados de tamaño. Corazón de tamaño normal.
Impresión: Enfermedad pumonar multifocal. Puede corresponder a neumonía multifocal (en resolución). Otra posibilidad es una neumonía organizada post infecciosa. Nódulo sólido pulmonar en el segmento lateral del lóbulo inferior derecho, indeterminado